INFORME DE TC DE TÓRAX

HALLAZGOS:
Tráquea y bronquios principales permeables y de calibre normal. No se observan focos de condensación. Opacidad nodular en el lóbulo medio de 5 mm de aspecto residual. Escasas bandas lineales de aspecto atelectásico subsegmentario basal izquierdo. Discreto derrame pleural laminar bilateral. Grandes vasos de configuración y calibre conservado. Corazón de tamaño normal. No se observan linfonodos hiliares o mediastínicos aumentados de tamaño. No se observan adenopatías axilares o en las regiones cervicales inferiores. Glándulas suprarrenales normales.

IMPRESIÓN:
Discreto derrame pleural laminar bilateral. Bandas atelectásicas subsegmentarias basales izquierdas.